TC DE TÓRAX

HALLAZGOS:
Arbol traqueobronquial principal permeable. Pequeño nódulo de 3mm localizado en segmento apicoposterior. A nivel del segmento basal medial a derecha se evidencia imagen cistoídea con contenido aéreo de aproximadamente 1,9 mm. Pequeñas áreas de disminución de densidad centrolubulillares, de aspecto enfisematoso. No se evidencian condensaciones ni otras alteraciones a nivel del parénquima pulmonar. Banda atelectásica subsegmentaria a nivel del lóbulo inferior izquierdo. Sin evidencias de derrame pleural ni neumotórax. Grandes vasos mediastínicos de calibre y trayecto normal. Cámaras cardiacas de tamaño normal. No se evidencian adenopatías mediastínicas.

IMPRESIÓN:
Pequeño nódulo en segmento apicoposterior de aspecto indeterminado. Enfisema pulmonar centrolobulillar de escasa cuantía y quiste pulmonar a nivel del lóbulo inferior derecho